Tomografía computada de tórax
Hallazgos: Árbol traqueo-bronquial principal permeable. No se observa focos de condensación. Enfisema centrolobulillar de similar cuantía respecto a estudio previo. Nódulo sólido de 7 mm y opacidad nodular de 8 mm en LM sin cambios. No han aparecido nuevos nódulos. Superficies pleurales y pericardio sin alteraciones. Corazón de tamaño normal. Grandes vasos mediastínicos de trayecto y calibre normales. No se observan linfonodos mediastínicos aumentados de tamaño. Linfonodos periesofágicos sin cambios. Esqueleto torácico sin lesiones de carácter agresivo.
Impresión: Nódulos pulmonares estables. Enfisema pulmonar.